INFORME DE TC DE TÓRAX

DESCRIPCIÓN DE HALLAZGOS:
En el presente control se han resuelto los focos de bronquiolitis visibles previamente, tenue opacidad en vidrio esmerilado residual. Persisten atelectasias subsegmentarias bibasales. No se observa nuevos focos de condensación ni nódulos sospechosos. No se evidencia derrame pleural. Aorta de calibre normal. Tronco de la arteria pulmonar de 31 mm. Adenopatía paracardiaca derecha de 9 mm, de leve mayor tamaño. Fracturas costales derechas inferiores, sin cambios.

IMPRESIÓN DIAGNÓSTICA:
Resolución de focos de bronquiolitis. No observo opacidades pulmonares nuevas. Leve dilatación de la arteria pulmonar. Adenopatía paracardiaca derecha, de leve mayor tamaño, inespecífica.